Tomografía computada de tórax
Antecedentes clínicos de tabaquismo. Hallazgos de nódulos en radiografía de tórax no disponible. Hallazgos. Tráquea permeable. Masa mal delimitada hipovascular en lóbulo superior izquierdo que se extiende al hilio obliterando bronquios segmentarios anterior y ápico - posterior y estenosando el lingular superior. Infiltra también la arteria lobar superior, pero la vena pulmonar superior está respetada. No se observa infiltración de la pared torácica, tampoco de la carina Engrosamiento septal y del intersticio axial liso en todo el pulmón izquierdo. Opacidades nodulares en vidrio esmerilado peribroncovasculares en el lóbulo inferior derecho. Leve derrame pleural izquierdo, no se observa nódulos ni realce pleural. Corazón de tamaño normal. Calcificación en arterias coronarias y stent en territorio coronario DA y circunflejo. Hipodensidad subendocárdica anteroseptal y apical, que corresponde a secuelas de infarto. Arteria pulmonar de calibre conservado. Aorta de calibre normal, con placas de ateroma calcificadas en el cayado. Linfonodos cervical inferior izquierdo y paratraqueal inferior derecho de 7 mm. No se observa linfonodos mayores de 10 mm. No se identifica lesiones óseas.
Impresión: Masa pulmonar en lóbulo superior izquierdo, según lo descrito, de aspecto neoplásico. Engrosamiento intersticial pulmonar izquierdo, que ha corresponder a congestión linfática o a linfangitis carcinomatosa. Leve derrame pleural izquierdo. Opacidades en vidrio esmerilado en el lóbulo inferior derecho, de naturaleza indeterminada. Secuelas de infarto ventricular izquierdo. Ateromatosis aortocoronaria.